Hallazgos: La aorta torácica presenta calibre normal (38 mm. del segmento ascendente y 27 mm. del segmento descendente). Ya no se observa evidencia de hematoma mural actual, solo ateromatosis mixta del segmento descendente. La disección aórtica que comprometía la aorta abdominal aún es visible, pero de menor tamaño, a modo de ejemplo el diámetro máximo de la aorta, ubicado en el segmento abdominal a nivel de la emergencia de las arterias renales en el estudio actual es de 33 mm., y la extensión céfalo caudal del falso lumen es de aproximadamente 6 cm. (estudio anterior casi 12 cm.). Los troncos supraaórticos se ven permeables, de calibre normal. Las ramas intraabdominales se ven permeables. Tronco celíaco, arteria mesentérica superior y arteria renal izquierda nacen del lumen verdadero al igual que la arteria mesentérica inferior, mientras la arteria renal derecha nace del lumen falso. No se observa signos de isquemia visceral. No hay derrame pleural ni pericárdico. Hay calcificación de las arterias coronarias. En forma incidental se encontró múltiples divertículos que comprometen el colon izquierdo y sigmoides sin evidencias de complicación inflamatoria actual. Persiste aneurisma de la arteria ilíaca derecha, que tiene un diámetro de 19 mm., lo que no hay variado. Hay bronquiectasias cilíndricas del lóbulo medio el cual se observa disminuido de volumen. Opacidad plana de aspecto nodular en el plano cisural derecho.
Impresión: Control de disección aórtica tipo B, con compromiso principalmente del segmento abdominal, con menor tamaño del falso lumen y menor diámetro máximo de la aorta con respecto a control anterior. No se observa nuevas lesiones aórticas, tampoco signos de hematoma mural actual. Ateromatosis coronaria. Diverticulosis de colon. Bronquiectasias y atelectasia parcial del lóbulo medio.